TOMOGRAFÍA COMPUTADA DE TÓRAX

HALLAZGOS:
Examen limitado por artefacto de movimiento que degrada la calidad de la imagen. Se obtiene buena opacificación de la arteria pulmonar y sus ramas. No se observan defectos de llene endovasculares en el árbol arterial pulmonar que sugieran trombos. Tronco de la arteria pulmonar de 34 mm de diámetro. Relación VD/VI < 1. Leve ateromatosis cálcica aórtica. No se observan linfonodos mediastínicos aumentados de tamaño. Corazón aumentado de tamaño. Hernia hiatal por deslizamiento. Superficies pleurales y pericardio sin alteraciones. Árbol traqueo-bronquial principal permeable. Engrosamiento bronquial bilateral. Dilatación aislada en bronquio subsegmentario basal derecho. Disminución de la vascularización pulmonar en los lóbulos inferiores y en parches en los lóbulos superiores. Los cortes de los lóbulos inferiores fueron obtenidos en espiración y evidencian retención aérea. Atelectasias subsegmentarias en lóbulos inferiores, lóbulo medio y língula. No se observan focos de condensación. Nódulo pulmonar paracisural de 6 mm en el lóbulo medio. Acuñamiento anterior de cuerpos vertebrales dorsales T6 y T7.

IMPRESIÓN DIAGNÓSTICA:
Examen sin evidencias de tromboembolismo pulmonar. Disminución de la atenuación pulmonar asociado a engrosamiento de la vía aérea, sugerente de una bronquiolitis constrictiva. Dilatación del tronco de la arteria pulmonar. Hernia hiatal por deslizamiento.